Informe de TC de tórax
Hallazgos: En el hemitórax izquierdo se observan dos perdigones en ubicación subpleural en relación al lóbulo inferior izquierdo y uno intraparenquimatoso en el segmento superior del lóbulo inferior, y una laceración lineal del parénquima pulmonar en relación al trayecto de uno de estos perdigones y algunas bandas atelectásicas basales. No se observan hematomas intrapulmonares. Condensación subpleural basal izquierda asociado a discreto derrame pleural. No se observa neumotórax residual. Seis de los perdigones se encuentran en la pared costal. Leve enfisema subcutáneo. Fractura en el arco posterior de la sexta y séptima costilla izquierda En hemitórax derecho no se observan alteraciones significativas. Grandes vasos y corazón de configuración y tamaño normal. Arbol tráqueo bronquial permeable.
Impresión: Heridas por arma de fuego. Condensación y bandas atelectásicas basales izquierdas. Pequeña laceración lineal pulmonar izquierda. Discreto derrame pleural izquierdo Fracturas costales izquierdas. Leve enfisema subcutáneo. No se observa neumotórax residual.